INFORME DE TC DE TÓRAX

HALLAZGOS:
Vía aérea central principal permeable. No se identifican focos de condensación ni nódulos pulmonares sospechosos. Superficies pleurales y pericardio sin alteraciones. No se observa derrame pleural. Grandes vasos mediastínicos de calibre y trayecto conservados. Corazón de tamaño normal. Linfonodos mediastínicos, hiliares y axilares menores de 10 mm. Tejido tímico en mediastino visceral, de morfología habitual. Esqueleto torácico sin lesiones de aspecto agresivo.

IMPRESIÓN DIAGNÓSTICA:
Estudio torácico sin hallazgos patológicos.